TC de tórax

Descripción de hallazgos:
Árbol traqueo-bronquial principal permeable. Pulmones hipoinsuflados, sin imágenes de condensación ni nódulos sospechosos. Cisura accesoria de la vena ácigos. Superficies pleurales y pericardio sin alteraciones. Corazón de tamaño normal. Grandes vasos mediastínicos de trayecto y calibre normales. No se observan linfonodos mediastínicos ni axilares aumentados de tamaño. Esófago distendido con contenido endoluminal. Esqueleto torácico sin lesiones infiltrativas ni traumáticas.

Impresión:
Examen sin hallazgos patológicos.